Hallazgos:
Situs solitus bronquial, visceral y atrial. Concordancia auriculoventricular y ventrículo arterial. Drenaje venoso sistémico normal. Se observa cuatro venas pulmonares (dos en cada lado) drenando en la aurícula izquierda y una vena pulmonar que drena los segmentos anterior y apicoposterior del lóbulo superior izquierdo que desemboca en la vena innominada, esta vena mide aproximadamente 8 mm de diámetro. La língula drena en la vena pulmonar superior izquierda que desemboca en la aurícula izquierda. Cámaras cardíacas de tamaño normal, no se observa derrame pericárdico. El origen de las arterias coronarias impresiona normal. Raíz aórtica de calibre normal. Arco aórtico izquierdo. Troncos supraaórticos permeables y configuración habitual. Aorta descendente de calibre normal. No se observa coartación ni colaterales de importancia. Vía aérea principal permeable. No se observa focos de condensación ni derrame pleural. Esqueleto torácico sin lesiones de aspecto agresivo y traumático.

Impresión:
Drenaje venoso pulmonar anómalo parcial del lóbulo superior izquierdo a vena innominada, según lo descrito.